TOMOGRAFÍA COMPUTADA DE TÓRAX

ANTECEDENTES CLÍNICOS:
Sospecha de tromboembolismo pulmonar, ascitis, Obs cáncer gástrico versus obstrucción intestinal.

HALLAZGOS:
Contraste subóptimo del lecho arterial pulmonar periférico. En estas condiciones, no se observa defectos de llenado que sugieran trombos. Tronco arterial pulmonar de calibre normal. Corazón de tamaño normal, no se observa derrame pericárdico. Aorta torácica permeable y de calibre normal. No se observaron adenopatías. Esófago distendido, con contenido líquido. Derrame pleural bilateral leve. Vía aérea principal permeable, abundantes secreciones en el bronquio fuente derecho. Focos nodulares de vidrio esmerilado peribroncovasculares parcheados en el lóbulo superior izquierdo, que se acompañan de algunos focos de relleno alveolar en la língula y en los lóbulos inferiores. También hay otros focos de vidrio esmerilado tenues en el lóbulo superior derecho. Dos nódulos sólidos de 3 y 6 mm en el segmento basal lateral del lóbulo inferior izquierdo (184 y 167). Sin lesiones óseas de carácter agresivo. Secuela de fractura del sexto arco costal posterior derecho. Pequeña costilla cervical derecha, como variante anatómica.

IMPRESIÓN:
Sin evidencia tromboembolismo pulmonar. Focos de vidrio esmerilado y de relleno alveolar pulmonares bilaterales, pueden ser de origen inflamatorio - Infeccioso. Leve derrame pleural bilateral. Pequeños nódulos pulmonares del lóbulo inferior derecho, de naturaleza indeterminada.